INFORME DE TC DE TÓRAX

HALLAZGOS:
Pulmones levemente hipoinsuflados. Árbol tráqueo bronquial principal permeable. No se observan focos de condensación. Pequeño nódulo de 4 mm, en el aspecto póstero medial del segmento ápico posterior del lóbulo superior izquierdo. Adyacente a el se observa otros dos pequeños nódulos menores de 4 mm. Nódulo de 4 mm en el segmento anterior del lóbulo superior izquierdo. No se observan otros nódulos de aspecto sospechoso. Engrosamiento de septos interlobulillares, mayor en las regiones basales. Leve derrame pleural derecho y laminar al lado izquierdo, con atelectasia pasiva de los segmentos basales más posteriores. Corazón aumentado de tamaño y principalmente cavidades izquierdas. Aorta torácica de calibre normal con múltiples placas ateromatosas calcificadas. Adenopatías mediastínicas paratraqueales aorto pulmonares subcarinales de hasta 12 mm de diámetro. Tiroides aumentada de tamaño con un nódulo tiroideo derecho, con algunas calcificaciones que mide 28 mm. No se observa derrame pericárdico.

IMPRESIÓN DIAGNÓSTICA:
Cardiomegalia. Signos de edema pulmonar intersticial. Leve derrame pleural derecho y laminar a izquierda, con atelectasia pasiva en los segmentos posteriores más basales. Ateromatosis cálcica aórtica. Nódulo tiroideo derecho.